TC de tórax

Hallazgos:
Árbol tráqueo-bronquial principal permeable. Grandes vasos mediastínicos de trayecto y calibre normal. Placas de calcio en aorta y coronarias. Aorta ascendente de 28 mm de diámetro. Aorta descendente de 25 mm de diámetro. Tronco arteria pulmonar de 22 de diámetro. Pulmones bien insuflados, sin imágenes de condensación. Enfisema centrolobulillar bilateral, simétrico, extenso y de predominio superior. Signos de fibrosis de predominio basal y periférico con panal de abejas, patrón reticular y bronquiectasias por tracción. No se observan nódulos mayores de 3 mm. No se observa derrame pleural. Linfonodos mediastínicos levemente aumentados de tamaño. Corazón de tamaño normal. Hernia hiatal por deslizamiento.

Impresión diagnóstica:
Enfisema pulmonar asociado a fibrosis con patrón UIP. Aterosclerosis aórtica y coronaria. Hernia hiatal.